Tomografía computada de tórax

Hallazgos:
Vía aérea principal permeable. No se observan imágenes de condensación. Atelectasia parcial del lóbulo inferior izquierdo. No se observa derrame pleural ni neumotórax. Grandes vasos mediastínicos de trayecto y calibre normales. Corazón de tamaño normal. No se observa linfonodos mediastínicos mayores de 10 mm. Gran hernia hiatal de 16 cm, que ocupa el hemitorax inferior izquierdo, contiene fondo y cuerpo gástrico, colon y tejido adiposo. El anillo mide 5 cm. aproximadamente.

Impresión diagnóstica:
Gran hernia hiatal.